TC de tórax
Descripción de hallazgos: Artefacto se flujo en tronco y ramas principales de arteria pulmonar. Defectos de llene centrales en las ramas arteriales para el lóbulo medio y língula, los cuales distienden el vaso, compatibles con trombos de aspecto agudo. Tronco de la arteria pulmonar de calibre aumentado, mide 35 mm de diámetro. Cámaras cardiacas de tamaño conservado, con relación VD/VI > 1. Grandes vasos mediastínicos sin alteraciones. No se observan linfonodos mediastínicos aumentados de tamaño. Leve derrame pleural derecho, con atenuación de agua, con escaso componente intracisural. Pericardio sin alteraciones. Árbol traqueo-bronquial principal permeable. Atelectasias subsegmentarias pasivas basales derechas. No se observan nódulos mayores a 4 mm. Tenues áreas de vidrio esmerilado basales derechas. Esqueleto torácico sin lesiones traumáticas ni infiltrativas evidentes. Esófago con sonda en su interior, cuyo extremo distal se ubica infradiafragmático.
Impresión: Compatible con tromboembolismo pulmonar, de aspecto agudo, en ramas para el lóbulo medio y língula, con signos de sobrecarga de cavidades derechas. Leve derrame pleural derecho con atelectasias pasivas parciales basales ipsilaterales. Aéreas de vidrio esmerilado basales derechas inespecíficas.